INFORME DE TC DE TÓRAX
HALLAZGOS: Tráquea y bronquios principales permeables. Masa de densidad de partes blandas lingular perihiliar de aproximadamente 50 x 37 x 45 mm, que produce disminución de calibre de los vasos, invade y obstruye el lumen del bronquio segmentario lingular superior, con atelectasia secundaria distal. Atelectasia parcial del lóbulo inferior izquierdo. Nódulos pulmonares derechos en número mayor a 10 de hasta 6 mm. Disminución de volumen del segmento apical y posterior del lóbulo superior derecho, asociado a bronquiectasias quísticas, atelectasias y calcificaciones, de aspecto cicatricial. Moderado derrame pleural izquierdo. No se observa derrame pleural derecho. Leve derrame pericárdico. Corazón de tamaño normal. Calcificaciones coronarias. Grandes vasos mediastínicos de trayecto y calibre normales, permeables. Ateromatosis cálcica aórtica. Linfonodo paratraqueal inferior izquierdo de 11 mm en el eje menor. Restantes linfonodos mediastínicos menores de 10 mm. Lesiones líticas en cuerpos vertebrales T7, T12 y L1, la primera relacionada a fractura por aplastamiento. Pequeños nódulos hipodensos tiroideos derechos.
IMPRESIÓN DIAGNÓSTICA: Masa de aspecto neoplásico lingular, con compromiso endobronquial y atelectasia secundaria. Nódulos pulmonares derechos que pueden corresponder a implantes secundarios. Adenopatía mediastínica izquierda. Lesiones líticas en cuerpos vertebrales dorsales y lumbares asociadas a acuñamientos vertebrales, que pueden ser de origen secundario. Moderado derrame pleural izquierdo. Ateromatosis aorto-coronaria.